TOMOGRAFÍA COMPUTADA DE TÓRAX
HALLAZGOS: El corazón presenta un adelgazamiento parietal en la región apical, hacia el septo de hasta 5 mm e hipodensidad subendocárdica con el uso de contraste, que impresiona corresponder a una secuela isquémica. La pared lateral apical se observa levemente hipertrófica. Leve dilatación aneurismática del ápex. En los reconstrucciones precoces y tardías no se observan imágenes sospechosas de trombos intracavitarios. Aurícula izquierda aumentada de tamaño, sin trombos en su interior. Electrodos de estimulación con extremo en el VD. Calcificaciones en el anillo de la válvula mitral. Pequeña calcificación en la válvula aórtica. Raíz aórtica y arteria pulmonar de calibre conservado. Placas de ateroma en la pared aórtica y en arterias coronarias. Pericardio normal. Vía aérea permeable en. Leve engrosamiento de paredes bronquiales bilateral. Foco de aumento atenuación en vidrio esmerilado en el lóbulo superior derecho, inespecífico. Leve derrame pleural bilateral mayor en el lado izquierdo. Atelectasia pasiva pulmonar adyacente. Bandas atelectásicas subsegmentarias derechas. Linfonodos hiliares y mediastínicos de tamaño normal. Esqueleto torácico sin lesiones de aspecto agresivo.
IMPRESIÓN: Secuela isquémica apical izquierda, leve dilatación apical. No se observan hallazgos sugerentes de trombos en este estudio. Dilatación auricular izquierda. Leve derrame pleural bilateral. Pequeño foco de vidrio esmerilado superior derecho inespecífico.